Informe de TC de tórax

Hallazgos:
Respecto al estudio previo persiste una colección hidro aérea ocupando el plano pleural, a derecha, de similar cuantía, distribuida fundamentalmente en tercio inferior, con realce de sus paredes. Tubo traqueal bien posicionado. Pulmones persisten con compromiso difuso caracterizado por múltiples áreas de aumento de la densidad en vidrio esmerilado y algunos focos de condensación, asociado a septos engrosados en ambos campos pulmonares de similar cuantía que en el estudio previo disponible, lobectomía inferior derecha. Aorta y arteria pulmonar permeable en los segmentos visibles. Corazón de tamaño normal. Derrame pleural izquierdo, de similar cuantía que en estudio previo. No observo derrame pericárdico. Los segmentos visibles del abdomen muestran una lesión hipodensa esplénica compatible con un infarto, leve ascitis, y dilatación de la vía biliar intra y extrahepática. Tubo de drenaje, que en la actualidad tiene su extremo distal dirigido hacia la cara posterior del tercio medio del hemitórax derecho. Múltiples fracturas costales a derecha, algunas de ellas desplazadas.

Impresión:
Control de empiema derecho, el que presenta similar cuantía que en el estudio precedente. Compromiso pulmonar difuso principalmente expresado como vidrio esmerilado, de similar cuantía. Adenopatías mediastínicas. Infarto esplénico, dilatación de la vía biliar.